Informe de TC de tórax
Hallazgos: Tráquea y bronquios principales permeables. Dilatación bronquial cilíndrica en los lóbulos inferiores, língula y lóbulo medio. Nódulos centrolobulillares pequeños sólidos bilaterales, la mayoría con morfología en "árbol en brote", dentro de los lóbulos, predominando en lóbulos superiores y segmentos basales de los lóbulos inferiores. Se acompañan de otros nódulos más grandes de similar distribución y de focos de condensación peribroncovasculares del segmento superior del lóbulo inferior derecho rodeados de vidrio esmerilado y de condensaciones pequeñas subpleurales en el segmento basal anterior del lóbulo inferior derecho. Leve enfisema pulmonar paraseptal y trazas de enfisema centrolobulillar. No se observa derrame pleural. Corazón de tamaño normal. Calcificaciones coronarias. Pericardio fino. Grandes vasos mediastínicos de trayecto y calibre normal. Ateromatosis aórtica y de troncos supraaórticos. No se observaron adenopatías. Pequeña hernia hiatal por deslizamiento. Esqueleto torácico sin lesiones destructivas. Secuelas de fracturas costales anteriores derechas. Nódulo sólido de 9 mm mamario izquierdo, inespecífico.
Impresión diagnóstica: Focos de condensación pulmonares derechos y signos de bronquiolitis infecciosa bilateral. Entre los diagnósticos diferenciales considerar mycobacterias. Bronquiectasias bilaterales. Ateromatosis aortocoronaria. Pequeña hernia hiatal.